TOMOGRAFÍA COMPUTADA DE TÓRAX

ANTECEDENTES:
TVP. Obs tromboembolismo pulmonar.

HALLAZGOS:
En el territorio vascular pulmonar se observa un defecto de llene en la arteria para los segmentos basal posterior y lateral del lóbulo inferior derecho. El tronco de la arteria pulmonar es de calibre normal. Corazón de tamaño normal. La relación VD - VI es menor de 1. No se observan trombos intracavitarios. Aorta torácica de calibre normal con placas de ateroma en el cayado. Tráquea y bronquios permeables. No se observan focos de condensación o derrame pleural. En el mediastino posterior, adyacente y contactando con la pared del esófago se observa una formación nodular homogénea, de 25 X 16 mm en el eje axial, de contornos bien delimitados y densidad intermedia en este estudio con contraste. La pared la tráquea y vertebra adyacente se observan normales. No hay adenopatías regionales. Linfonodos supraclaviculares y axilares normales. Estructura ósea sin lesiones.

IMPRESIÓN:
Hallazgos compatibles con tromboembolismo pulmonar sin signos de sobrecarga derecha. Nódulo mediastínico posterior que podría corresponder a un quiste de duplicación.